TOMOGRAFÍA COMPUTADA DE TÓRAX
HALLAZGOS: Tráquea permeable con contenido espumoso adosado a la pared traqueal compatible con secreciones. Bronquios principales permeables. Pulmones expandidos con compromiso difuso caracterizado por quistes subpleurales y bronquiectasias por tracción de distribución preferente periférica y predominio en las bases. Nódulo pulmonar de 7 mm. en segmento ápico posterior del lóbulo superior izquierdo, otro nódulos son de aproximadamente 5 mm. en segmento posterior del lóbulo superior derecho, y basal anterior del lóbulo inferior derecho. No observo áreas de condensación. Algunas bandas pleuro-parenquimatosas retráctiles en ambos vértices pulmonares asociadas a bronquiectasias por tracción. Corazón y vasos del mediastino de calibre y trayecto normales. Las imágenes del abdomen superior muestran cálculos renales bilaterales e imagen sugerente de quiste hepático.
IMPRESIÓN: Enfermedad pulmonar difusa fibrosa, de patrón tomográfico corresponde a probable FIP. Nódulos pulmonares de aspecto indeterminado, de acuerdo con antecedentes de artritis reumatoides que pudieran corresponder a nódulos necrobióticos. Litiasis renal.